TC DE TÓRAX

HALLAZGOS:
Examen técnicamente adecuado, con buena opacificación de la arteria pulmonar y sus ramas. No se observan defectos de llene en el árbol arterial pulmonar compatibles con trombos. Tronco de la arteria pulmonar de 24 mm de diámetro. Cámaras cardiacas de tamaño conservado, con relación VD/VI < 1. Grandes vasos mediastínicos de calibre normal. No se observan linfonodos mediastínicos aumentados de tamaño. No se observa derrame pericárdico ni pleural. Placas engrosadas pleurales bilaterales laterales y posteriores Árbol traqueo-bronquial principal permeable. Pulmones sin imágenes de condensación. Nódulos pulmonares subpleurales de hasta 4 mm, en el segmento apical (imagen 78 y 87), y anterior (imagen 156) del LSD. Atelectasias subsegmentarias bibasales. Leve cantidad de enfisema paraseptal en ambos ápices pulmonares. Esqueleto torácico sin lesiones óseas traumáticas ni destructivas.

IMPRESIÓN DIAGNÓSTICA:
Leve enfisema pulmonar. Atelectasias subsegmentarias bilaterales. Placas pleurales engrosadas bilaterales, considerar dentro del diagnóstico diferencial enfermedad por asbesto. Correlacionar con antecedentes y controlar. Nódulos pulmonares derechos, inespecíficos.